Informe de TC de tórax

Hallazgos:
Tráquea y bronquios principales permeables. Estructuras vasculares mediastínicas de trayecto y calibre normales. No se observa linfonodos mediastínicos aumentados de tamaño. Corazón de tamaño normal. Pericardio fino. Tronco de la arteria pulmonar de calibre normal. Calcificación paredes aórticas. No se observa derrame pleural. Imágenes aisladas de enfisema paraseptal y centrolobulillar. No se observan neumomediastino, neumotórax ni derrame pleural.